Tomografía computada de tórax
Hallazgos: Árbol traqueobronquial principal permeable. Pequeño traqueocele posterolateral derecho. No observo focos de condensación. En el segmento anterior del LSI se observa una opacidad nodular en vidrio esmerilado de 6 mm (imagen 99). Atelectasia subsegmentaria basal izquierda asociada a leve derrame pleural ipsilateral. Finas bandas atelectásicas en el lóbulo medio, inferior derecho y língula. Corazón de tamaño normal. No observo derrame pericárdico. Grandes vasos mediastínicos de trayecto y calibre conservados. No observo linfonodos mediastínicos aumentados de tamaño. Aumento de tamaño difuso de la glándula tiroides. Esqueleto torácico sin lesiones infiltrativas ni traumáticas evidentes.
Impresión: Nódulo pulmonar subsólido izquierdo, de naturaleza indeterminada. Se sugiere controlar. Atelectasia subsegmentaria basal izquierda asociada a leve derrame pleural Bocio difuso.